Tomografía computada de tórax
Hallazgos: Catéter venoso central yugular derecho con extremo distal en vena cava superior. Árbol traqueo-bronquial principal permeable. Pulmones adecuadamente insuflados. Opacidades reticulares bilaterales asociadas asociado a tenues áreas en vidrio esmerilado. No se identifican nódulos sospechosos mayores a 5 mm. Quiste aéreo de 9 mm en lóbulo superior derecho. Atelectasias segmentarias bibasales. Superficies pleurales y pericardio sin alteraciones. Corazón de tamaño normal. Grandes vasos mediastínicos de trayecto y calibre normales. No se observan linfonodos mediastínicos aumentados de tamaño. Esqueleto torácico sin lesiones traumáticas ni de aspecto agresivo.
Impresión: Opacidades reticulares bilaterales asociadas a tenues áreas de vidrio esmerilado, que pueden estar en el contexto de su patología de base. Quiste aéreo en el lóbulo superior derecho.